TC DE TÓRAX
DESCRIPCIÓN DE HALLAZGOS: Árbol tráqueo-bronquial principal permeable. Grandes vasos mediastínicos de trayecto y calibre normal. Pulmones bien insuflados. Múltiples focos parcheados en todos los lóbulos pulmonares, de áreas de vidrio esmerilado, de predominio periféricos. No se observan focos de condensación ni nódulos de aspecto sospechoso. Atelectasia subsegmentaria lingular. No se identifica derrame pleural ni neumotórax. Linfonodos paratraqueales derechos de hasta 10 mm eje corto, posiblemente reactivos. No se observan otros linfonodos mediastínicos aumentados de tamaño. Corazón de tamaño normal. Hígado con disminución difusa de su densidad.
IMPRESIÓN DIAGNÓSTICA: Hallazgos altamente sugerentes de neumonía por COVID. Esteatosis hepática.